HALLAZGOS:
Respecto a tomografía previa ha aumentado el derrame pleural izquierdo, que actualmente es de cuantía moderada con espesor de unos 2,5 cm, tiene una densidad espontánea cercana al agua (no se uso contraste) y determina atelectasia del lóbulo inferior izquierdo. No se observa signos de loculación. La valoración del pulmón expandido se ve limitada por artefacto de movimiento respiratorio. Pequeñas áreas de aumento de la densidad “vidrio esmerilado” peribronquiales a izquierda. Tubo traqueal bien posicionado. Tráquea y bronquios principales permeables. Sonda enteral por esófago torácico con extremo dirigido al abdomen. Vía venosa izquierda con extremo en vena cava superior y catéter de hemodiálisis derecho con extremo distal insinuado en la aurícula derecha. Catéter de derivación por pared torácica derecha, con líquido laminar en su vecindad. Resto sin variación significativa respecto del estudio previo, en particular no se observa neumotórax.

IMPRESIÓN:
Incremento del derrame pleural izquierdo, atelectasia de lóbulo inferior izquierdo. Pequeños focos de vidrio esmerilado en pulmón izquierdo probablemente reflejando compromiso infeccioso.